TC de tórax
Hallazgos: Vía aérea principal permeable. No se observan focos de condensación ni nódulos de carácter sospechoso. Nódulo sólido de 4 mm en el segmento apical del lóbulo superior derecho (imagen 65). Opacidad en vidrio esmerilado de distribución periférica que compromete el segmento ápico posterior del lóbulo superior izquierdo y la língula, con bandas parenquimatosas subsegmentarias en el mismo lóbulo. Superficies pleurales y pericardio sin alteraciones. Corazón de tamaño normal. No se observan linfonodos mediastínicos aumentado de tamaño. Grandes vasos mediastínicos de calibre y trayecto normales, con placas de ateromas calcificadas en el arco aórtico, origen de los vasos supraaórticos y de las arterias coronarias. Esqueleto torácico sin lesiones traumáticas ni infiltrativas evidentes.
Impresión: Opacidades en vidrio esmerilado en el LSI, compatibles con un proceso inflamatorio - Infeccioso. Nódulo sólido en el lóbulo superior derecho, de naturaleza indeterminada. Ateromatosis aorto-coronaria.